Tomografía computada de tórax
Hallazgos: Se compara con tomografía computada previa del 08/07/2015 Tráquea y bronquios principales permeables. No se observa foco de condensación ni nódulos pulmonares sospechosos. No se observa derrame pleural. Adenopatías axilares bilaterales, las mayores de hasta 25 mm de diámetro (de mayor tamaño en relación a control previo). Linfonodos mediastínicos paratraqueales y prevasculares, de tamaño dentro de rangos normales pero definitivamente de mayor tamaño en relación a control previo. Adenopatías cervicales posteriores, también de mayor tamaño en relación a control previo Adenopatías paracardíaca derecha, sin cambios significativos . Corazón de tamaño normal. Pericardio fino. No se observa derrame pleural
Impresión diagnóstica: Control Macroglobulinemia de Waldenstrom, con crecimento de adenopatías axilares y cervicales y aumento de tamaño de linfonodos mediastínicos.